Tomografía computada de tórax

Hallazgos:
Árbol traqueobronquial principal permeable. Engrosamiento parietal de la tráquea distal y del bronquio principal derecho, asociados a aumento de atenuación del tejido adiposo circundante, sin cambio con respecto a estudio previo. Bronquiolectasias aisladas en el lóbulo inferior izquierdo. No han aparecido nuevos focos de relleno alveolar. Opacidades peribronquiolares apicales en los lóbulos superiores, algo mayores a izquierda, sin cambios significativos. Otras imágenes similares más pequeñas en los lóbulos inferiores. Mínimo engrosamiento septal liso en los lóbulos superiores, mayor a derecha. Atelectasia crónica parcial del lóbulo superior izquierdo, con leve mayor vidrio esmerilado circundante. Tenue patrón de atenuación en mosaico pulmonar bilateral. Grandes vasos mediastínicos de calibre normal. Corazón de tamaño normal. Leve derrame pericárdico. Tejido con densidad de partes blandas que rodea bronquio principal derecho y la carina, que también se extiende rodeando el eje broncovascular del segmento apical del lóbulo inferior derecho, determinando disminución de calibre de la vía aérea, también sin cambios con respecto estudio previo. No se observan lesiones óseas de aspecto agresivo. Catéter venoso central yugular derecho con extremo distal en vena cava superior.

Impresión:
Tejido con densidad partes blandas hiliar derecho y subcarinal, según lo descrito, posiblemente en contexto de enfermedad de base, sin cambios significativos. Signos inflamatorios de la vía aérea bilaterales, también sin cambios. Leve derrame pericárdico.